Tomografía computada de tórax

Descripción de hallazgos:
Tráquea y bronquios principales permeables y de calibre normal. Pequeño nódulo de 4 mm en el segmento anterior del lóbulo superior derecho. Dos pequeños nódulos de 2 y 3 mm en el segmento ápico-posterior del lóbulo superior izquierdo. No se observan focos de condensación. Superficies pleurales normales, sin derrame. Grandes vasos de configuración y calibre normal. Corazón de tamaño normal. No se observan linfonodos hiliares o mediastínicos aumentados de tamaño. Glándulas suprarrenales normales.

Impresión:
Pequeños nódulos pulmonares de naturaleza indeterminada. No se observa otros hallazgos.